DESCRIPCIÓN DE HALLAZGOS:
Vía aérea principal permeable. No se observa focos de condensación. Pequeños nódulos de hasta 3 mm en el lóbulo superior derecho y segmento lateral del lóbulo medio. Nódulos de 4 mm (2) en segmento basal lateral del lóbulo inferior derecho y basal anteromedial del lóbulo inferior izquierdo. Imagen quística de 5 mm en segmento superior del lóbulo inferior izquierdo, inespecífica. No se observa derrame pleural. Grandes vasos mediastínicos de trayecto y calibre normales. Corazón de tamaño normal. Linfonodos mediastínicos de tamaño normal. Esqueleto óseo torácico sin lesiones destructivas. Pequeña imagen hipodensa de 4 mm en el lóbulo tiroideo derecho.

IMPRESIÓN:
Pequeños nódulos pulmonares de naturaleza indeterminada.